Hallazgos: Examen técnicamente adecuado, con buen contraste de la arteria pulmonar y sus ramas. No se observan defectos de llene del árbol arterial pulmonar compatibles con tromboembolismo. Tronco de la arteria pulmonar de 26 mm de diámetro. Grandes vasos mediastínicos de trayecto y calibre normal. Sin signos de disección aórtica. Árbol tráqueo-bronquial principal permeable. Pulmones bien insuflados, sin sombras de condensación. Pequeño nódulo calcificado de 2 mm de diámetro en el segmento apical del lóbulo superior derecho. No se observa derrame pleural ni neumotórax. No se observa linfonodos mediastínicos aumentados de tamaño. Corazón de tamaño normal. No se observan lesiones del esqueleto torácico.
Impresión: Pequeño nódulo pulmonar calcificado, de aspecto benigno, en lóbulo superior derecho. Examen negativo para tromboembolismo pulmonar, disección aórtica y neumotórax.